TC DE TÓRAX
HALLAZGOS: Árbol traqueo-bronquial principal permeable. Engrosamiento difuso de las paredes bronquiales. Moderado enfisema centrolobulillar, mayor en lóbulos superiores. No se observa imágenes de condensación ni nódulos sospechosos. Superficies pleurales y pericardio sin alteraciones. Aumento de tamaño de aurícula y ventrículo izquierdos. Grandes vasos mediastínicos de trayecto y calibre normales. Ateromatosis aortocoronaria y de vasos supraaorticos. Linfonodo periesofágico de 9 mm, sin cambios significativos. Pequeños focos escleróticos vertebrales de aspecto no agresivo. Cambios degenerativos de la columna dorsal. Secuelas de fracturas costales bilaterales.
IMPRESIÓN DIAGNÓSTICA: Sin evidencias de diseminación secundaria. Moderado enfisema pulmonar. Cardiomegalia a expensas de cámaras izquierdas. Ateromatosis aortocoronaria y de vasos supraaórticos.